TC de tórax

Antecedentes clínicos:
Lobectomía basal derecha. Sospecha de neumonía. Se compara con tomografía interno de agosto.

Hallazgos:
Persiste hidroneumotórax derecho organizado sin variaciones. Secreciones bronquiales. El pulmón derecho actualmente se observa completamente atelectásico y condensado En el pulmón izquierdo se observan focos de condensación periféricos y peribroncovasculares en el lóbulo superior, rodeados de vidrio esmerilado. Moderado derrame pleural izquierdo con signos de loculación. Cambios actínicos mediales en el pulmón izquierdo. Grandes vasos mediastínicos y corazón sin cambios. No se observan evidentes adenopatías hiliares o mediastínicas. Catéter venoso con extremo en vena cava inferior. Estructura ósea sin lesiones destructivas. Suturas metálicas esternales. Edema de pared torácica. Leve cantidad de líquido libre intraabdominal.

Impresión:
Extensa condensación y atelectasia pulmonar derecha y focos de condensación en el lóbulo superior izquierdo, con mayor probabilidad de etiología infecciosa. Hidroneumotórax derecho organizado sin variaciones significativas. Derrame pleural izquierdo moderado con signos de tabicación.